DESCRIPCIÓN DE HALLAZGOS: Traquea y bronquios permeables, de calibre normal. Parénquima pulmonar de estructura normal, sin focos de condensación. Pequeño nódulo de LID de 3 mm (imagen 184) sin cambios. Superficies pleurales normales, sin derrame. Grandes vasos del mediastino de trayecto y calibre normal. Corazón de tamaño normal. No se observan adenopatías hiliares o mediastínicas. No se identifican lesiones óseas.
IMPRESIÓN DIAGNÓSTICA: Pequeño nódulo pulmonar derecho sin variaciones.